TC de tórax

Descripción de hallazgos:
Tubo endotraqueal en posición adecuada. Línea venosa en vena cava superior. No se observa neumotórax. Pequeño foco de condensación con componente atelectásico en el segmento basal posterior del lóbulo inferior derecho. También se observa una banda de condensación periférica en el lóbulo inferior izquierdo, posiblemente de origen hipoventilatorio. No se observa derrame pleural de gran cuantía. Silueta cardíaca de tamaño normal. Pequeño nódulo de naturaleza indeterminada de 4 mm de diámetro en el segmento lateral del lóbulo medio.